HALLAZGOS:
Se explora dirigidamente territorio de arteria pulmonar, los vasos explorados evidencian calibre normal, sin defectos endoluminales sugerentes de tromboembolismo. Tráquea y bronquios de calibre normal. Persiste derrame pleural derecho moderado, con múltiples burbujas de gas, loculado hacia anterior, presenta áreas de mayor densidad, especialmente en el lóbulo superior, posiblemente hemáticas. Atelectasia en lóbulo inferior izquierdo sin cambios. Persiste además en el derrame en pleural izquierdo leve a moderado, asociado a importante engrosamiento y realce pleural. Engrosamiento pleural en el anterior a nivel de reborde mediastínico y cisural mayor ipsilateral que no ha variado. No se han agregado focos de condensación. Pequeñas imágenes quísticas aéreas en el pulmón derecho, inespecíficas y sin cambios. También persisten algunos micronódulos centrolobulillares bilaterales. Corazón de tamaño normal. No se ha agregado derrame pericárdico. Aorta de calibre y trayecto normales. Pequeñas adenopatías torácicas internas, subcarinales y retrocrural, sin cambios. No se han agregado adenopatías en mediastino. Pared del tórax continua. Leve enfisema de partes blandas anterior derecho asociado a aumento en la densidad, sin variación. No se han agregado abscesos. No se identifica lesiones óseas.

IMPRESIÓN:
Examen sin evidencia tromboembolismo pulmonar. No hay variaciones significativas respecto del control previo del 28 de agosto del 2018.